TC de tórax

Descripción de hallazgos:
Árbol tráqueo-bronquial principal permeable. No se observa imágenes de condensación. Nódulo sólido subpleural de 4 mm en el segmento apical del lóbulo superior derecho de 4 mm (imagen 129), que previamente medía 2 mm. Restantes nódulos sólidos, la mayoría subpleurales, de hasta 6 mm en todos los lóbulos pulmonares que no han variado en tamaño ni número respecto a examen previo. Enfisema paraseptal substancial y centroacinar moderado. Bula apical izquierda de 5 cm. Bandas atelectásicas bibasales. Superficies pleurales sin alteraciones. Leve dilatación biventricular. Calcificaciones coronarias. Discreto derrame pericárdico. Grandes vasos mediastínicos de trayecto y calibre normal. Calcificaciones parietales en aorta y troncos supraaórticos. No se observa linfonodos mediastínicos aumentados de tamaño. Tampoco se identifican lesiones óseas de aspecto agresivo.

Impresión:
Pequeño nódulo superior derecho de leve mayor tamaño. Estabilidad de los restantes nódulos pulmonares bilaterales. Moderado enfisema pulmonar. Leve dilatación biventricular. Discreto derrame pericárdico. Ateromatosis aortocoronaria y supraaórtica.